Hallazgos:
Árbol tráqueo-bronquial principal permeable. En el lóbulo superior derecho se identifica dos pequeños nódulos no mayores de 2 a 3 mm. de diámetro, sin variaciones. Han desaparecido las bandas atelectásicas basales. Las estructuras vasculares mediastínicas no presentan alteraciones, salvo algunas placas calcificadas en las paredes aórticas. Pulmones bien insuflados, sin sombras de condensación ni nódulos. No se observa derrame pleural. No se observa linfonodos mediastínicos aumentados de tamaño. Corazón de tamaño normal.